Tomografía computada de tórax
Hallazgos: Aorta torácica levemente dilatada en porción tubular ascendente ajustado por edad y sexo la que mide hasta 36 mm. Restantes segmentos aórticos de calibre normal. Placas de ateroma aórticas parcialmente calcificadas. No se identifican flaps de disección ni hematomas murales. Las medidas de la aorta son las siguientes: Anillo aórtico 19 x 25 mm. Seno de Valsalva 31 x 32 x 30 mm Aorta ascendente 35 x 36 mm. Aorta ascendente distal 33 x 32 mm. Arco aórtico 28 x 27 mm. Aorta descendente proximal 25 x 28 mm. Aorta descendente distal supradiafragmática 20 x 24 mm. Troncos vasculares supraaórticos de calibre normal, permeables. Origen de arteria vertebral izquierda desde el cayado aórtico como variante de la normalidad. Corazón de tamaño normal. Ateromatosis parcialmente calcificada en arterias coronarias. Válvula aórtica tricúspide. Arteria pulmonar de calibre normal. Placas hipodensas no obstructivas en arterias esplácnicas visibles. Tráquea y bronquios de calibre normal, permeables. Nódulo con densidad en vidrio esmerilado de 8 mm en segmento superior del lóbulo inferior izquierdo (imagen 88) que determina retracción cisural. No se identifican otras lesiones nodulares pulmonares ni áreas de condensación. No hay evidencias de derrame pleural. No se identifican adenopatías en mediastino. No se observan lesiones óseas destructivas. Cambios degenerativos de la columna dorsal. Cálculo de 7 mm en la vesícula biliar. Lesiones de aspecto quístico simples hepáticas de 11mm.
Impresión diagnóstica: Discreta dilatación de la aorta tubular ascendente, sin evidencias de complicación. Ateromatosis aortocoronaria. Nódulo en vidrio esmerilado en el lóbulo inferior izquierdo. Colelitiasis.